Antecedentes:
Obs hipertensión intracraneal, sepsis de foco desconocido. Se cuenta un estudio de hace 26 días para comparar.

Hallazgos:
Árbol traqueobronquial principal permeable, tubo traqueal bien situado, a 46 mm de la carina. Algunas secreciones en el bronquio fuente derecho. ascenso del hemidiafragma izquierdo. Atelectasia basal posterior izquierda, no se observa condensaciones. Leve enfisema paraseptal bilateral. Opacidad nodular focal del segmento anterior del lóbulo superior derecho, de 9 mm, no presenta cambios significativos (imagen 164), así como tampoco el pequeño nódulo de 3 mm en segmento medial del lóbulo medio (imagen 205). Derrame pleural leve a izquierda. No se identifica derrame pericárdico. Grandes vasos mediastínicos permeables, dilatación aneurismática de la aorta ascendente y porción supradiafragmática de la descendente, miden 40 y 47 mm respectivamente, placas ateromatosas parcialmente calcificadas. Se ha instalado un catéter yugular izquierdo con extremo distal se encuentra en la vena innominada. Corazón de tamaño normal. La adenopatía hiliar derecha presenta similar tamaño, mide 24 mm. No se identifica otras adenopatías. El esqueleto torácico no muestra lesiones óseas traumáticas ni destructivas. Sonda transesofágica con extremo distal infradiafragmático. Fino catéter sobreproyectado en las partes blandas de la región cervical anterior derecha.

Impresión diagnóstica:
Derrame pleural leve a izquierda. Nódulos pulmonares derechos sin cambios. Leve enfisema pulmonar. Adenopatía hiliar derecha estable. Aneurisma de aorta torácica ascendente y descendente asociado a ateromatosis, sin cambios significativos.